TC DE TÓRAX

HALLAZGOS:
Dilatación y defectos de llene centrales que comprometen el territorio arterial pulmonar segmentario para lóbulo inferior derecho, língula, lóbulo superior derecho, así como ramas subsegmentarias en ambos lóbulos inferiores y lóbulo superior derecho. Foco de condensación periférico tringular de base pleural de densidad heterogénea en el segmento anterior del lóbulo superior derecho. Dos pequeños nódulos de 3 mm en el segmento anterior del lóbulo superior derecho de localización endobronquial (imágenes 104 y 114). Vía aérea principal permeable. Arteria pulmonar de calibre normal, mide 26 mm. Dilatación de la aorta ascendente, mide 41 mm. Corazón levemente aumentado de tamaño, la relación VD/VI menor de 1. Leve crecimiento auricular izquierdo de 25 cm2. No se observa derrame pleural. No se identifica adenopatías mediastínicas ni axilares. Secuela de mastectomía y vaciamiento axilar bilaterales. No se identifica lesiones óseas destructivas.

IMPRESIÓN:
Tromboembolismo pulmonar bilateral de aspecto agudo segmentario y subsegmentario, sin signos de sobrecarga de cavidades derechas. Foco condensación del lóbulo superior derecho, que puede corresponder a infarto - hemorragia pulmonar. Dilatación de aorta ascendente. Cardiomegalia leve por dilatación de cavidades izquierdas. Pequeños nódulos pulmonares derechos de naturaleza indeterminada.